INFORME DE TC DE TÓRAX
HALLAZGOS: Árbol traqueo-bronquial principal permeable. Condensación atelectásica del lóbulo medio y segmento basal lateral derecho, asociado a atelectasias sebsegmentarias bibasales. Nódulo sólido de 5 mm en el segmento anterior del LSD. No observo derrame pleural. Corazón de tamaño normal. Pericardio sin alteraciones. Grandes vasos mediastínicos de trayecto y calibre normales. No se observan linfonodos mediastínicos aumentados de tamaño. Ascenso diafragmático derecho. Fractura del aspecto posterior de la undécima costilla izquierda. Esteatosis hepática difusa.
IMPRESIÓN: Condensación atelectásica del lóbulo medio y segmento basal lateral derecho. Ascenso diafragmático derecho. Nódulo sólido en el segmento anterior del LSD, inespecífico. Fractura del aspecto posterior de la undécima costilla izquierda. Esteatosis hepática difusa.